Hallazgos:
Árbol tráqueo bronquial principal permeable. Pequeñas áreas de impactación mucosa hacia el segmento apical del lóbulo superior derecho. Pulmones adecuadamente insuflados, sin imágenes de condensación. No se observa nódulos sospechosos. Mínimo enfisema paraseptal apical izquierdo. Superficies y pericardio sin alteraciones. Corazón algún aumentado de tamaño. Grandes vasos mediastínicos de calibre y trayecto normales. Ateromatosis cálcica aórtica. No se observa linfonodos mediastínicos aumentados de tamaño. Esqueleto torácico sin lesiones traumáticas ni destructivas evidentes. Marcapaso en región pectoral izquierda, con electrodos en aurícula y ventrículo derechos. Stent en origen del tronco celíaco. Leve adelgazamiento parenquimatoso de los riñones y dos nódulos hipodensos renales izquierdos de hasta 29 mm, con el aspecto quistes.

Impresión diagnóstica:
Ateromatosis aórtica. Mínimo enfisema pulmonar. Cardiomegalia leve.